TC de tórax

Hallazgos:
Árbol traqueo-bronquial principal permeable. Pulmones adecuadamente insuflados, no se observa imágenes de condensación. Enfisema paraseptal y centrolobulillar bilateral de predominio superior. Bula adyacente al segmento apicoposterior del LSI, que mide hasta 20 mm. Nódulo parcialmente calcificado que mide 15 x 9 mm en LSI (imagen 122), con retracción pleural asociada. Pequeños nódulos calcificados bilaterales, menores de 2 mm. Superficies pleurales y pericardio sin alteraciones. Corazón de tamaño normal. Grandes vasos mediastínicos de trayecto conservado. Leve dilatación de aorta ascendente, que mide hasta 42 mm. Ateromatosis calcificada de tronco arterial braquiocefálico derecho en su origen, aortico y coronario. Múltiples linfonodos mediastínicos que miden menos de 10 mm en su diámetro menor. Esqueleto torácico sin lesiones traumáticas ni infiltrativas evidentes. Espondilosis dorsal.

Impresión:
Nódulo pulmonar izquierdo parcialmente calcificado, de aspecto benigno. Enfisema pulmonar. Leve dilatación de aorta ascendente. Ateromatosis aorto-coronaria.